TC de tórax
Hallazgos: Vía aérea principal permeable, con algunas secreciones en el lumen de la tráquea. Discreto engrosamiento bilateral de las paredes bronquiales. No se observa focos de condensación. Opacidad nodular alargada de 5 mm en el lóbulo medio (imagen 190). Tenues densidades centrolobulillares poco definidas en los lóbulos superiores, posiblemente en relación con hábito tabáquico. Leve enfisema paraseptal y centrolobulillar de predominio en lóbulos superiores. No se observa derrame pleural. Grandes vasos mediastínicos permeables y de calibre normal. Corazón de tamaño normal. Linfonodos mediastínicos de tamaño normal. No se observa adenopatías hiliares. Pequeña hernia hiatal por deslizamiento. Esqueleto torácico sin lesiones destructivas. Pequeños quistes renales corticales bilaterales.
Impresión: Enfisema pulmonar. Pequeño nódulo pulmonar en el lóbulo medio de naturaleza indeterminada.